DESCRIPCIÓN DE HALLAZGOS: Árbol tráqueo-bronquial principal permeable. Grandes vasos mediastínicos de calibre normal. Aorta torácica elongada, con ateromatosis cálcica. Derrame pleural bilateral moderado, mayor a derecha, asociado a condensación atelectásica de los segmentos basales posteriores bilateral. No se observa linfonodos mediastínicos aumentados de tamaño. Corazón de tamaño normal. Persiste imagen nodular en mediastino posterior sin cambios con respecto a estudio previo. Nódulo cavitado de 6 mm en el lóbulo medio.